TC de tórax

Descripción de hallazgos:
Se logra adecuada opacificación de arteria pulmonar y de ramas principales no identificando imagenes intraluminales sugerentes de trombos. El tronco de la arteria pulmonar mide 26 mm. La relación VD/VI mayor a 1. Condensaciones periféricas con disminución de volumen, de base pleural con vertice hacia el hilio, con arteria aferente central en segmento lateral y posterior basal derechas. Bandas atelectásicas bibasales. Árbol tráqueo-bronquial principal permeable. Atenuación homogenea del parenquima pulmonar. Grandes vasos mediastínicos de trayecto y calibre normal. No se observa derrame pleural. No se observa linfonodos mediastínicos aumentados de tamaño. Corazón de tamaño normal.

Impresión:
Examen sin signos de Tromboembolismo pulmonar. Condensaciones basales a derecha y bandas atectasicas bibasales. Signos de sobrecarga ventricular derecha.